INFORME DE TC DE TÓRAX

HALLAZGOS:
Árbol traqueo-bronquial principal permeable. No se observa imágenes de condensación ni nódulos. Leve enfisema pulmonar paraseptal. Tenues densidades micronodulares centrolobulillares de lóbulos superiores, posiblemente por bronquiolitis respiratoria en relación con hábito tabáquico. Superficies pleurales y pericardio sin alteraciones. Corazón de tamaño normal. Grandes vasos mediastínicos de trayecto y calibre normales. Catéteres yugular derecho y catéter epicutáneo derecho con extremo distal en vena cava superior. No se observan linfonodos mediastínicos aumentados de tamaño. Esqueleto torácico sin lesiones.

IMPRESIÓN:
Enfisema pulmonar leve.